TC de tórax
Hallazgos: Árbol traqueo-bronquial principal permeable. Disminución de volumen pulmonar izquierdo, asociado a cambios cicatriciales en la base. Engrosamiento pleural residual. Algunas bronquiectasias tubulares en región paravertebral del tercio medio e inferior del LSI. Disminución de densidad la base del hemitórax izquierdo en relación a las bronquiectasias compatible con atrapamiento aéreo. No se observa nódulos sospechosos. No se observa focos de condensación, derrame pleural ni neumotórax. Pericardio sin alteraciones. Corazón de tamaño normal. Grandes vasos mediastínicos de trayecto y calibre normales. No se observa linfonodos mediastínicos aumentados de tamaño. Esqueleto torácico sin lesiones destructivas ni traumáticas.
Impresión: Cambios cicatriciales asociados a lobectomía inferior izquierda Bronquiectasias tubulares izquierdas